Tomografía computada de tórax
Hallazgos: Tráquea y bronquios principales permeables. Pequeño nódulo de 2 mm de diámetro en el segmento anterior del lóbulo superior izquierdo (imagen 71). Estructuras vasculares mediastínicas de trayecto y calibre normales. No se observa linfonodos mediastínicos aumentados de tamaño. Corazón de tamaño normal. Pericardio fino. No se observa derrame pleural.
Impresión: Pequeño nodulo pulmonar de naturaleza indeterminada